Hallazgos:
En el territorio vascular pulmonar no se observan defectos de llene que sugieran tromboembolismo. El tronco de la arteria pulmonar es de calibre normal y la relación ventrículo derecho - ventrículo izquierdo es menor de uno. Placas de ateroma calcificadas en la aorta. Calcificación de arterias coronarias. Corazón de tamaño normal. No se observa derrame pericárdico. Tráquea y bronquios permeables y de calibre normal. Engrosamiento de paredes bronquiales centrales bilateralmente que pueden ser secundario a cambios inflamatorios. Hipoinsuflación pulmonar. No se observan focos de condensación ni nódulos. Opacidades residuales en los lóbulos superiores y escasas imágenes de enfisema paraseptal. No hay signos evidentes de edema pulmonar. Calcificación pleural basal derecha. Hay una interrupción del diafragma en la región basal derecha compatible con una hernia con contenido adiposo.

Impresión diagnóstica:
Examen negativo para tromboembolismo pulmonar. Engrosamiento de paredes bronquiales posiblemente por cambios inflamatorios. Leve enfisema pulmonar. Ateromatosis aórtica. Placa pleural derecha calcificada. Hernia diafragmática posterior.